TC de tórax

Hallazgos:
Se logra adecuado contraste a nivel de arteria pulmonar y ramas segmentarias. No se observan defectos de llene sugerentes de trombos. Arteria pulmonar a nivel de la bifurcación de calibre normal. Cámaras cardiacas de tamaño normal, sin desviación de septo y con relación VD/VI menor a 1. Árbol tráqueo-bronquial principal permeable. Grandes vasos mediastínicos de trayecto y calibre normal. Focos de condensación bibasales, bilaterales. Leve derrame pleural bilateral, mayor a izquierda. No se observa linfonodos mediastínicos aumentados de tamaño. Prótesis mamarias bilaterales Moderado enfisema subcutáneo.

Impresión diagnóstica:
Examen negativo para tromboembolismo pulmonar. Leve derrame pleural bilateral. Focos de condensación bibasales.